Tomografía computada de tórax

Hallazgos:
Árbol tráqueo-bronquial principal permeable. Grandes vasos mediastínicos de trayecto norma. Arteria pulmonar de calibre aumentado, mide hasta 3.2 mm. Opacidades pulmonares difusas en vidrio esmerilado, bilaterales, asociado a engrosamiento septal y edema de cisuras. Nódulo pulmonar de 3 mm en el segmento apicoposterior del LSI: Nódulo de 4,.8 mm en el segmento lateral del LMD. Nódulo de 5 mm en el segmento basal lateral del LII. No se observa derrame pleural. Linfonodos mediastínicos discretamente aumentados de tamaño. Corazón aumentado de tamaño.

Impresión:
Cardiomegalia. Enfermedad pulmonar difusa, cuyas características son compatibles con edema pulmonar. Nódulos pulmonares de aspecto inespecifico.